TC de tórax
Hallazgos: Árbol tráqueo-bronquial principal permeable. Grandes vasos mediastínicos de trayecto y calibre normal. Se observa una gran masa que compromete gran parte del mediastino anterior, con densidad de partes blandas, que envuelve el nacimiento de los vasos supraaorticos, de 10 x 5 cms; otra masa de similares características parahiliar derecha, de 6 x 4 cms. Pulmones bien insuflados. Foco de condensación paracardiaco en el segmento anterior del lóbulo superior izquierdo. No se observa derrame pleural. Corazón de tamaño normal.
Impresión: Masa de mediastino anterior, que puede corresponder a un conglomerado de adenopatias, compatible con diagnóstico de referencia. Foco de condensación en el segmento anterior del lóbulo superior izquierdo.